Informe de TC de tórax

Hallazgos:
Vía aérea principal permeable. Tubo traqueal a 66 mm de la carina. Focos de condensación y atelectasia parcial del LID y língula y completo del LII. Algunas opacidades reticulares pulmonares bilaterales periféricas. Derrame pleural bilateral leve. Grandes vasos mediastínicos permeables. El tronco de la arteria pulmonar mide 32 mm. Calcificaciones parietales aórticas. Corazón de tamaño conservado. Calcificaciones coronarias. Reservorio subcutáneo pectoral derecho con catéter con extremo distal en aurícula derecha. Catéter central a izquierda con extremo distal en vena innominada, donde se identifica una imagen hipodensa en relación el extremo del catéter. No se observan linfonodos mediastínicos mayores de 10 mm. Sonda enteral avanzada a abdomen. Esqueleto torácico sin lesiones destructivas.

Impresión diagnóstica:
Condensación y atelectasia parcial de língula y LID y global del LII. Leve derrame pleural bilateral. Dudosa imagen de trombo en relación a extremo de catéter central izquierdo. Aumento de calibre del tronco arterial pulmonar. Ateromatosis aortocoronaria.